Tomografía computada de tórax
Descripción de hallazgos: Artefacto de movimiento respiratorio. Tráquea y bronquios principales permeables. No se observan imágenes de condensación ni nódulos pulmonares sospechosos. Engrosamiento septal liso y tenue opacidad en vidrio esmerilado difuso, como signos de congestión. Finas bandas atelectásicas bilaterales. Pericardio sin alteraciones. Derrame pleural bilateral, laminar a derecha y leve- moderado a izquierda, con atelectasia pasiva de los segmentos basales del lóbulo inferior izquierdo. Corazón aumentado de tamaño. Calcificaciones en vasos coronarios. Grandes vasos mediastínicos de calibre y trayecto conservados. Placas ateromatosas calcicas en aorta descendente. Tronco de la arteria pulmonar mide 26 mm. No se identifican defectos de llene en ramas principales de la arteria pulmonar. No se observan linfonodos mediastínicos ni axilares mayores de 10 mm. Esqueleto torácico sin lesiones de aspecto infiltrativo evidentes. Leve dilatación del esófago. Pequeña calcificación en el plano del tejido mamario derecho.
Impresión: Cardiomegalia y signos de congestión pulmonar. Leve derrame pleural bilateral, de mayor cuantía a izquierda, con atelectasia de los segmentos basales del lóbulo inferior izquierdo.. Ateromatosis aortocoronaria.